TC de tórax

Hallazgos:
Defecto de llene en arteria segmentaria posterior del lóbulo superior derecho y subsegmentaria del segmento basal anterior del lóbulo inferior derecho, compatible con trombos. Tronco de la arteria pulmonar mide 26 mm. Corazón de tamaño normal. La relación ventrículo derecho- ventrículo izquierdo es menor que 1. Aorta torácica de trayecto y calibre conservado. Placas de calcio en la pared aórtica. Linfonodos hiliares y mediastínicos de tamaño normal. Traquea y bronquios permeables. Parénquima pulmonar de estructura conservada, sin focos de condensación ni nódulos sospechosos. No se observa derrame pleural. Hernia hiatal por deslizamiento. Vía venosa con extremo en vena cava inferior.

Impresión:
Hallazgos compatibles con tromboembolismo pulmonar, sin signos de sobrecarga ventricular derecha. Hernia hiatal por deslizamiento. Ateroesclerosis aórtica.